Tomografía computada de tórax
Hallazgos: Arbol tráqueo bronquial principal. Persisten áreas de atenuación en vidrio esmerilado principalmente en lóbulo medio derecho, y algunas áreas en el lóbulo basal derecho y língula izquierda, sin cambios respecto a examen previo. Imagen aislada de enfisema centro lobulillar en ambos pulmones. Persiste nódulo pulmonar de bordes irregulares en el segmento ápico posterior del lóbulo superior izquierdo de 6 mm. sin cambios respecto a tomografía computada previa. Algunos nódulos calcificados pulmonares en ambos lóbulos superiores. No se observan linfonodos mediastínicos aumentados de tamaño, algunos calcificados en la región subcarinal. Se observan suturas esternales y válvula de reemplazo aórtico. Gruesas calcificaciones del septo interventricular. No se observa derrame pericárdico. No observo derrame pleural. Clips quirúrgicos en el segmento basal anterior del lóbulo inferior derecho.
Impresión: Control de neumonía criptogénica organizada sin cambios significativos respecto a examen previo.